TC de tórax
Hallazgos: Vía aérea principal permeable. No se observa focos de condensación. Nódulos pulmonares bilaterales de distribución aleatoria, destacando varios peribroncovasculares lobulados, el mayor en el segmento basal posterior del lóbulo inferior izquierdo de 24 mm en su eje mayor. No se observa derrame pleural. Grandes vasos mediastínicos permeables. Corazón de tamaño normal, no se observa derrame pericárdico. Adenopatías subcarinales, prevascular izquierda, hiliares izquierdas y en el ligamento pulmonar izquierdo de hasta 17 mm en el eje menor, con centro hipodenso y realce periférico heterogéneo. Las adenopatías del hilio izquierdo determinan leve disminución de calibre de las ramas de la arteria pulmonar. Gran masa hipervascular en el espesor de los músculos de la región escapular izquierda, asociada a extensa osteólisis escapular, de aproximadamente 7,1 x 5,6 x 10 cm, se acompaña de adenopatías axilares y retropectorales ipsilaterales de hasta 11 mm. Los nódulos pulmonares y las adenopatías antes descritas presentan similar comportamiento con el medio contraste que el tumor escapular. Compromiso lítico y esclerótico de la cabeza humeral izquierda.
Impresión: Masa osteolítica escapular izquierda de aspecto neoplásico asociada a adenopatías mediastínicas, hiliares izquierdas, axilares y retropectorales izquierdas y nódulos pulmonares bilaterales compatibles con implantes secundarios. Compromiso mixto de la cabeza humeral izquierda.